Tomografía computada de tórax

Antecedente clínico: CA testicular seminoma operado de 1013. Tráquea y bronquios principales permeables. Bronquio traqueal.. No se observa nódulos pulmonares. No se observa derrame pleural. Corazón de tamaño normal. Pericardio sin alteraciones. Grandes vasos mediastínicos de calibre y trayecto conservados. No se observa linfonodos mediastínicos aumentados de tamaño. Tejido tímico en mediastino anterior, sin variaciones. Puente óseo entre primer y segundo arco costales derechos.

Impresión:
Sin evidencia de diseminación intratorácica de su enfermedad de base.